Hallazgos: Tráquea, bronquios principales permeables. Pulmones poco insuflados, atelectasia parcial de ambos lóbulos superiores mayor derecha, sin cambios significativos. No observo opacidades pulmonares nuevas, en especial no hay foco de consolidación parenquimatosa. Ya no se observa derrame pleural derecho, el derrame izquierdo es actualmente laminar. Persiste abundantes adenopatías supraclaviculares y axilares bilaterales, en todo los compartimentos del mediastino, y ambos hilios pulmonares, sin cambios. Derrame pericárdico de leve cuantía. Vía venosa central yugular derecha con extremo distal en aurícula derecha.
Impresión: Poliadenopatías mediastínicas, supraclaviculares y axilares bilaterales compatible con trastorno linfoproliferativo. Resolución del derrame pleural derecho. Disminución del izquierdo. Leve derrame pericárdico, sin cambios. No se demostró foco neumónico en este estudio. Opacidades de aspecto residual en ambos lóbulos superiores mayor a derecha..